TC DE TÓRAX
HALLAZGOS: Vía aérea principal permeable. Algunos nódulos pulmonares bilaterales, el mayor de 8 mm en segmento lingular superior. Opacidades nodulares subsólidas en el lóbulo inferior izquierdo de hasta 14 mm. Imágenes quísticas pulmonares bilaterales, la mayor de 28 mm en relación a la cisura mayor izquierda. No se observa derrame pleural ni neumotórax. Grandes vasos mediastínicos de calibre normal. Corazón de tamaño normal. Linfonodos mediastínicos de tamaño conservado. Pequeña cantidad de tejido sólido en el mediastino anterior, por delante de los troncos supraaórticos, que pudiera corresponder a remanente tímico. Clips quirúrgicos en mediastino anterior. Pequeña hernia hiatal por deslizamiento. Leve dilatación de la vía biliar intra y extrahepática, especialmente a derecha, mide hasta 10 mm a nivel del colédoco.
IMPRESIÓN: Nódulos subsólidos pulmonares izquierdos y quistes pulmonares. Estos hallazgos pudieran estar en contexto de un síndrome linfoproliferativo considerando el antecedente de Timoma. Parece menos probable un cuadro inflamatorio . Se sugiere control precoz. Nódulos pulmonares bilaterales de naturaleza indeterminada.